INFORME DE TC DE TÓRAX
DESCRIPCIÓN DE HALLAZGOS: Árbol traqueo-bronquial principal permeable. No se observa focos de condensación. Bronquiectasias del segmento medial del lóbulo medio y de los lóbulos inferiores, asociadas a bandas atelectásicas. Moderado derrame pleural derecho. Leve derrame pleural izquierdo. Corazón de tamaño normal. Grandes vasos mediastínicos de trayecto y calibre conservados. No se observa adenopatías mediastínicas. No se observan lesiones óseas destructivas.
IMPRESIÓN DIAGNÓSTICA: Derrame pleural bilateral, de moderada cuantía a derecha y leve a izquierda.